TC DE TÓRAX

HALLAZGOS:
Tráquea y bronquios principales permeables. No se observa focos de condensación. Persisten múltiples nódulos cisurales bilaterales de menos de 5 mm, sin variaciones. Arteria pulmonar permeable. Aorta permeable con placas de ateroma hipodensas de superficie irregular en arco aórtico y aorta descendente, sin cambios respecto a exámen previo. Corazón de tamaño normal. No se observa linfonodos mediastínicos mayores de 10 mm. Persisten imágenes escleróticas en el esqueleto torácico, la más evidente en clavícula derecha. No han aparecido nuevas lesiones.

IMPRESIÓN:
Estudio sin variaciones respecto a control previo. INFORME PACIENTE PROTOCOLO SEGÚN RECIST LESIONES TARGET _ No hay LESIONES NO TARGET Nº Órgano Subsitio 1 Pulmón Nódulos cisurales Presente Ä 2 Huesos Vértebras, clavícula derecha, costillas Presente Ä LESIONES NUEVAS No hay